Hallazgos: Árbol traqueo-bronquial principal permeable. No se identifica imágenes de condensación ni nódulos sospechosos. Discretas opacidades en vidrio esmerilado en el segmento apicoposterior del lóbulo superior izquierdo, asociadas a mínima dilatación bronquiolar y retracción pleural. Superficies pleurales y pericardio sin alteraciones. Corazón de tamaño normal. Grandes vasos mediastínicos de trayecto y calibre normales. Estructuras vasculares colaterales en el plano adiposo subcutáneo de la pared toracoabdominal derecha. No se observa linfonodos mediastínicos aumentados de tamaño. Esqueleto torácico sin lesiones óseas traumáticas ni destructivas evidentes.
Impresión: Tenues opacidades pulmonares en el lóbulo superior izquierdo, inespecíficas, pudieran ser de origen residual.